Tomografía computada de tórax
Hallazgos: Examen técnicamente adecuado, con buena opacificación de la arteria pulmonar y sus ramas. No se observa defectos de llene en el árbol arterial pulmonar compatibles con trombos. Tronco de la arteria pulmonar de 25 mm de diámetro. Cámaras cardiacas de tamaño conservado, con relación VD/VI < 1. Ateromatosis coronaria. Derrame pericárdico de leve cuantía. Grandes vasos mediastínicos sin alteraciones. Calcificaciones parietales de aorta y troncos supra-aórticos. Adenopatías paratraqueales inferiores bilaterales, de hasta 13 mm. Moderada cantidad de derrame pleural bilateral, mayor a derecha. Árbol traqueo-bronquial principal permeable. Focos de relleno alveolar periféricos y peribroncovasculares de predominio en las bases, bilaterales, algunos nodulares. Imágenes de aspecto residual en ambos apices pulmonares. Engrosamiento del intersticio axial y periférico bilateral. Esqueleto torácico sin lesiones traumáticas ni infiltrativas evidentes. Cage intersomático en columna cervical inferior.
Impresión: Examen sin evidencias de tromboembolismo pulmonar. Signos de edema pulmonar. Focos de relleno alveolar bilaterales, posiblemente de origen inflamatorio-infeccioso. Moderado derrame pleural bilateral. Adenopatias paratraqueales, inespecíficas. Ateromatosis aorto-coronaria.